Informe de TC de tórax
Descripción de hallazgos: Examen técnicamente adecuado, con buena opacificación de la arteria pulmonar y sus ramas. No se observan defectos de llene en el árbol arterial pulmonar compatibles con trombos. Tronco de la arteria pulmonar de 18 mm de diámetro. Cámaras cardiacas de tamaño conservado, con relación VD/VI < 1. Grandes vasos mediastínicos sin alteraciones. No se observan linfonodos mediastínicos aumentados de tamaño. Superficies pleurales y pericardio sin alteraciones. Árbol traqueo-bronquial principal permeable. Pulmones hipoinsuflados, sin focos de condensación. La lesión pulmonar del lóbulo inferior izquierdo que se controla persiste de similar diámetro mayor, aumentando significativamente su componente solido, el cual alcanza actualmente 12 mm de diámetro mayor. No se reconocen otros nódulos sospechosos. Atelectasias subsegmentarias basales derechas. No se identifican lesiones infiltrativas evidentes en el esqueleto torácico. Nódulos tiroideos hipodensos.
Impresión: Examen sin evidencias de tromboembolismo pulmonar. Nódulo del lóbulo inferior izquierdo con significativo aumento de tamaño en su porción sólida, puede tener origen neoplásico. Resto del examen sin cambios significativos a consignar.